TC DE TÓRAX
DESCRIPCIÓN DE HALLAZGOS: Aorta de trayecto y calibre conservado, sin defectos de llene ni flaps de disección. Leve aumento de densidad espontánea y circunferencial aórtica en arco y porción ascendente, con aparente extensión al segmento proximal de la arteria subclavia izquierda. No se asocia a cambios inflamatorios periaórticos ni engrosamiento parietal. Placas de ateroma hipodensas parcialmente calcificadas en arco aórtico y aorta descendente, algunas de superficie irregular, identificando al menos tres pequeñas ulceraciones, no asociadas a cambios periaórticos evidentes. Placas de ateromatosas calcificadas en vasos supraaórticos. Corazón de tamaño normal. Placas calcificadas en vasos coronarios. No se observa linfonodos mediastínicos aumentados de tamaño. Linfonodos paraaórtico e hiliar izquierdo calcificados. Árbol traqueobronquial principal permeable. Parénquima pulmonar sin imágenes de condensación. Nódulos calcificados benignos. Pequeños nódulos sólidos menores de 4 mm, inespecificos. Leve reticulado periférico subpleural predominante en bases pulmonares, asociado a tenue vidrio esmerilado, inespecífico. Pericardio sin alteraciones. No se observa derrame pleural. No se aprecia lesiones óseas traumáticas ni destructivas evidentes. Cambios degenerativos multisegmentarios en columna vertebral. Disminución del espesor cortical renal, que puede traducir enfermedad renal crónica.
IMPRESIÓN: Examen sin imágenes sugerentes de disección aórtica. Ateromatosis aortocoronaria y de vasos supraaórticos, con algunas placas aórticas complejas. Aumento de la densidad parietal en aorta y vasos supraaórticos, hallazgo que pudiera estar en el contexto de cambios de aspecto inflamatorio. Se sugiere controlar.